Hallazgos: Árbol traqueo bronquial principal permeable. Parénquima pulmonar bien insuflados, presenta nódulo de 5 mm en segmento posterior del lóbulo superior derecho, nódulo de 3 mm en segmento lateral de lóbulo inferior izquierdo y nódulo subpleural de 5 mm en segmento basal antero medial de este mismo lóbulo. Atelectasia subsegmentaria basal medial del lóbulo inferior izquierdo. Múltiples opacidades tenues de opacidad en vidrio esmerilado, distribución centro lobulillar en campo pulmonar derecho. No observo engrosamiento septal ni de los planos cisurales. No observo derrame pleural. Catéter de hemodiálisis por vía superclavia derecha con extremo distal a nivel del ventrículo derecho. No observo derrame pleural. Corazón aumentado de tamaño. Aorta y arteria pulmonar de calibre normal. No observo adenopatías mediastínicas.
Impresión diagnóstica: Nódulos pulmonares de aspecto tomográfico indeterminado. Tenues opacidades en vidrio esmerilado a derecha, podrían ser una manifestación atípica de edema pulmonar.